TC de tórax

Hallazgos:
Se logra adecuado contraste a nivel de arteria pulmonar, ramas principales derecha, e izquierda, lobares, segmentarias y algunas subsegmentarias. Se observa defectos hipodensos endoluminales, compatibles con trombos, en relación a ramas subsegmentarias e nivel de segmento medial del lóbulo medio, segmento anterior del lóbulo superior derecho, segmentos anterior y apicoposterior del lóbulo superior izquierdo. Arteria pulmonar de calibre normal, mide hasta 28mm de diámetro máximo. Corazón de tamaño normal, sin derrame pericárdico.La relación ventrículo derecho - ventrículo izquierdo es menor a 1 y no se observa desviación del tabique interventricular hacia la izquierda. Aorta toráxica y troncos arteriales supra aórticos de calibre normales y permeables. Placas de ateroma calcificadas en arco aórtico y aorta descendente. Dilatación de venas ázigos y hemiázigos asociado a disminución de calibre de porción visible de vena cava inferior. Árbol tráqueo-bronquial principal de calibre normal y permeable. Pulmones bien insuflados, sin condensaciones. En el segmento anteromedial basal del lóbulo inferior izquierdo se observa nódulo calcificado de 3mm. Atelectasias subsegmentarias basales derechas. No hay derrame pleural ni neumotórax. No se observa linfonodos mediastínicos mayores a 10mm. Hernia diafragmática posterior derecha. Nódulo tiroídeo izquierdo, de 22mm.

Impresión:
Hallazgos compatibles con tromboembolismo pulmonar bilateral, subsegmentario. Atelectasias subsegmentarias basales derechas Dilatación de venas ázigos y hemiázigos asociado a disminución de calibre de porción visible de vena cava inferior. Ateromatosis calcica de la aorta torácica. Hernia diafragmatica posterior derecha. Nódulo tiroídeo izquierdo.